TC de tórax

Hallazgos:
Insuflación pulmonar adecuada. No identifico nódulos pulmonares. No se observa derrame pleural. Arbol traqueo bronquial principal permeable. Aneurisma de la aorta ascendente alcanzando un diámetro de aproximadamente 5 cm. La raíz aórtica mide 2,7 cm. a nivel del anillo, 4 cm. a nivel sinusal y 3,2 cm. en la unión sino tubular. Calcificaciones en arterias coronarias. Cámaras cardíacas de tamaño dentro de rangos normales.

Impresión:
Aneurisma de la aorta ascendente.